TC de tórax
Hallazgos: Árbol traqueo-bronquial principal permeable, con algunas secreciones traqueales. Leve dilatación bronquial cilíndrica en el lóbulo inferior derecho. Extenso derrame pleural izquierdo, de densidad líquida, sin signos de loculación, que desplaza el mediastino hacia la derecha y que determina atelectasia de gran parte del pulmón izquierdo. Tubo de drenaje pleural izquierdo con extremo distal en el receso posterior y basal del espacio pleural. Retículo periférico, asociado a tenue vidrio esmerilado y leve engrosamiento septal, sin un claro predominio cefalocaudal, con algunas bronquiolectasias por tracción. Tampoco panalización como rasgo predominante. Enfisema paraseptal sustancial y trazas de enfisema centrolobulillar. No se observa condensaciones ni nódulos en el pulmón derecho. El corazón presenta calcificación de la pared anteroseptoapical del VI, mínimo derrame pericárdico. Ateromatosis coronaria. Grandes vasos mediastínicos de calibre conservado. Algunas placas calcificadas parietales en aorta. Múltiples adenopatías en todos los grupos mediastínicos, con un conglomerado de 8 cm paraaórtico y subaórtico. Adenopatías hiliares derechas de hasta 23 mm en el eje menor y en cadena mamaria interna izquierda de 8 mm. No se logra determinar un plano de clivaje entre el conglomerado adenopático mediastínico izquierdo y la región central y anterior del pulmón izquierdo en este estudio no contrastado. Esqueleto torácico sin lesiones de aspecto agresivo. Espondilosis dorsal. Nódulo hipodenso exofítico renal derecho de 33 mm, de aspecto quístico. Divertículos de colon no complicados.
Impresión: Extenso derrame pleural izquierdo. Adenopatías mediastínicas bilaterales, hiliares derechas y en cadena mamaria interna izquierda, con conglomerado mediastínico izquierdo, según lo descrito. Signos de enfermedad pulmonar difusa pulmonar con patrón de posible neumonía intersticial usual. Enfisema pulmonar. Ateromatosis aortocoronaria. Secuela de infarto anteroseptoapical del VI. Mínimo derrame pericárdico.